TC de tórax
Hallazgos: Estudio realizado en tomógrafo computado de 128 canales, con gatillado electrocardiográfico en aorta torácica, y adquisición en fase angiográfica. Se obtienen imágenes de calidad diagnóstica. Aorta torácica La válvula presenta morfología tricúspide, con extensa calcificación y engrosamiento de sus velos. Las calcificaciones afectan velos, comisuras y sitios de inserción, sin extensión sub valvular significativa. El score de calcio de la válvula aórtica es de 4994,2 UA. Medidas (mm): Diámetros de anillo : 32 x 26 (área 6.97 cm2) Perímetro de anillo : 9.6 cm Senos de Valsalva : 37 x 38 x 39 Unión sino-tubular : 35 x 35 Aorta ascendente : 42 x 39 Arco aórtico : 26 Aorta torácica descendente : 23 A nivel diafragmático : 24 Distancia tronco izquierdo - anillo : 18 mm. Distancia c. derecha - anillo : 17 mm. Ángulos mejor proyección de trabajo: RAO 18° CAUD 27° Corazón aumentado de tamaño con dilatación biauricular y del ventrículo izquierdo. No se observa derrame pericárdico. Fracción de eyección del VI estimada en 24%. Arterias coronarias de origen convencional, dominancia derecha, con ateromatosis con predominio placas calcificadas, de mayor magnitud en la descendente anterior proximal. Troncos vasculares supraaórticos de origen convencional, permeables, con pequeñas placas calcificadas en su origen y en la bifurcación del tronco braquicefálico. Aorta abdominal Presenta un diámetro máximo de 28 mm y un diámetro mínimo de 21 mm. Calcificación: moderada. Tres dilataciones aneurismáticas fusiformes infrarrenales de hasta 28 mm, sin signos de complicación. Los grandes vasos (tronco celíaco, arterias esplénica, mesentéricas superior e inferior y arterias renales) se encuentran permeables, con placas calcificadas no significativas. La mayor se ubica en el origen de la arteria mesentérica superior con estenosis menor del 30%. No se demostró placas aorticas ulceradas. Arterias ilíacas diámetro mínimo (mm.): Derecha Iliaca común : 8.5 Iliaca externa : 9 Femoral común : 8 Izquierda Iliaca común : 9 Iliaca externa : 8 Femoral común : 6 Arterias ilíacas grado calcificación: Derecha Iliaca común : leve Iliaca externa : ausente Femoral común : ausente Izquierda Iliaca común : leve Iliaca externa : leve Femoral común : moderada Arterias ilíacas tortuosidad: Derecha Iliaca común : mínima Iliaca externa : mínima Femoral común : mínima Izquierda Iliaca común : mínima Iliaca externa : mínima Femoral común : mínima Arterias subclavias permeables, sin placas ateromatosas significativas, con leve tortuosidad, diámetro mínimo derecho de 8 mm e izquierdo de 7 mm. Otros hallazgos: Tronco de la arteria pulmonar dilatado, de 33 mm. Engrosamiento septal liso y del intersticio axial bilateral, de similar extensión. Focos de condensación peribroncovasculares en la língula y los lóbulos medio e inferiores, algunos nodulares, sin cambios. Atelectasia parcial de los lóbulos inferiores. Moderado derrame pleural bilateral no loculado, mayor a derecha, de discreta mayor cuantía. Quistes renales simples bilaterales de hasta 24 mm a derecha. Nódulo renal derecho tabicado en el polo superior de 26 mm y 36 UH (fase angiográfica). Divertículos de colon, no complicados. Prótesis bilateral de cadera. Extremo de sonda en el lumen vesical.
Impresión: Ateromatosis aortoilíaca leve, con accesos ilíaco femorales de amplitud suficiente de forma bilateral. Leve dilatación de la aorta ascendente y dilataciones aneurismáticas de la aorta infrarrenal no complicadas. Cardiomegalia con dilatación biauricular y del ventrículo izquierdo. Enfermedad ateromatosa coronaria. Dilatación de la arteria pulmonar, puede estar en el contexto de hipertensión pulmonar. Signos de edema pulmonar, sin cambios. Focos de condensación bilaterales. Moderado derrame pleural bilateral. Quistes simples renales bilaterales y nódulo renal derecho, puede corresponder a un quiste con contenido proteináceo o a una neoplasia.